Descripción de hallazgos: Vía aérea principal permeable, con algunas secreciones en el lumen de la tráquea. Bronquiectasias quísticas y varicosas bilaterales, algo mayores a derecha. Derrame pleural derecho moderado, sin signos de loculación, con densidad de agua. Derrame pleural izquierdo leve. Atelectasia parcial de los lóbulos inferiores. Nódulos centrolobulillares asociados a algunos nódulos más grandes y pequeños focos de relleno alveolar que comprometen los segmentos posteriores del los lóbulos superiores, lóbulo medio y lóbulos inferiores. No se observa neumotórax. Grandes vasos mediastínicos permeables y de calibre normal. Corazón de tamaño normal. Leve cantidad líquido pericárdico. Calcificaciones coronarias y en los velos de la válvula aórtica. Algunos linfonodos mediastínicos e hiliares de hasta 10 mm. Esófago distendido, con contenido heterogéneo y medio de contraste de examen reciente. Adyacente a la anastomosis esófago enteral, a nivel de la crura diafragmática derecha, se observa una colección líquida con burbujas de gas de aproximadamente 28 x 30 x 42 mm y líquido laminar y otras burbujas rodeando la anastomosis. No se observa salida del medio contraste a este nivel. Uno de los drenajes se encuentra en el lecho quirúrgico, adyacente a la colección antes descrita. Reservorio de quimioterapia subcutáneo pectoral derecho con extremo de catéter en vena cava superior. Sin lesiones óseas de carácter agresivo.
Impresión diagnóstica: Nódulos centrolobulillares y pequeños focos de condensación bilaterales, de aspecto inflamatorio, considerar neumonía aspirativa. Derrame pleural derecho moderado e izquierdo leve. Pequeña colección hidroaérea adyacente a la anastomosis, sin evidencias de filtración. Leve derrame pericárdico. Ateromatosis coronaria.